Informe de TC de tórax
Antecedentes: Observación neumonía. Lupus eritematoso sistémico.
Descripción de hallazgos: Tráquea y bronquios principales permeables. Pequeño foco de relleno alveolar en el segmento posterior de lóbulo superior derecho. También se identifican algunas pequeñas opacidades nodulares y en vidrio esmerilado de distribución peribronquial en lóbulo medio y escaso vidrio esmerilado en segmento basal posterior de lóbulo inferior derecho. No se identifican nódulos pulmonares mayores de 5 mm. Mínima cantidad de líquido pericárdico. No se observa derrame pleural. Corazón de tamaño normal. Grandes vasos mediastínicos de calibre y trayecto conservado. No se observan linfonodos mediastínicos mayores 10 mm. Esqueleto torácico sin lesiones de aspecto infiltrativo ni destructiva evidente. Vía venosa subclavia derecha, con extremo distal insinuado en aurícula derecha.
Impresión diagnóstica: Pequeño foco de relleno alveolar y opacidades en vidrio esmerilado del pulmón derecho, de aspecto inflamatorio infeccioso.